TC DE TÓRAX
HALLAZGOS: Tráquea y bronquios principales derechos permeables. Gran masa pulmonar heterogénea que compromete el lóbulo superior izquierdo de aproximadamente 15 x10 x 9 cm en sus diámetros longitudinal, anteroposterior y transverso, respectivamente. Esta masa oblitera el bronquio principal izquierdo y bronquios segmentarios superiores, contacta en el pericardio sin existir un plano de clivaje con este, además contacta la rama principal izquierda de la arteria pulmonar, produciendo áreas focales de disminución de calibre, sin obliterarla. Invade el tejido adiposo mediastínico en la región sub aórtica, y rodea las estructuras broncovasculares en hilio izquierdo. no se observan signos de invasión de la pared torácica, sin embargo el tejido esposo extrapleural que se observan mal delimitado y con moderada circulación colateral. En el LII se observan 2 nódulos pulmonares, el mayor de ellos de 6 mm (imagen 192). En el segmento anterior del LSD se observa otro nódulo de 6 mm (imagen 185). Bandas de aspecto cicatriciales en el segmento apical del LSD. Mínimo retículo subpleural basal bilateral, inespecífico. Atelectasia subsegmentaria basal izquierda. Leve derrame pleural izquierdo, sin signos de tabicación ni evidentes imágenes nodulares de la pleura. Corazón de tamaño normal. Mínimo derrame pericárdico. Grandes vasos mediastínicos de trayecto conservados. Placas de ateroma calcificadas aórticas y de arterias coronarias. Adenopatía prevascular de 11 mm. Adenopatía de la cadena mamaria interna izquierda de 10 mm. Esqueleto torácico sin lesiones infiltrativas evidentes. Nódulo suprarrenal izquierdo heterogéneo, de 15 mm. que puede corresponder a una lesión secundaria. Colecistolitiasis.
IMPRESIÓN: Gran masa pulmonar del lóbulo superior izquierdo, de aspecto neoplásico que se extiende hasta la región hiliar, con signos de invasión del tejido adiposo mediastínico y posible infiltración del pericardio adyacente. Nódulos pulmonares bilaterales y adenopatías mediastínicas. Derrame pleural izquierdo leve. Mínimo derrame pericárdico. Nódulo suprarrenal izquierdo. Colecistolitiasis.